Descripción de hallazgos:
Vía aérea principal permeable. Engrosamiento bronquial difuso. No se observan imágenes de condensación ni nódulos sospechosos mayores de 5 mm. Nódulo pulmonar calcificado de 3 mm, benigno. Pequeños quiste con contenido aéreo en el lóbulo inferior derecho. Corazón de tamaño normal. Calcificaciones en arterias coronarias. Grandes vasos mediastínicos de calibre y trayecto conservados. Ateromatosis calcificada en aorta vasos supraaórticos. Pericardio sin alteraciones. No se observa derrame pleural No se identifican adenopatías mediastínicas. Hernia hiatal por deslizamiento. Calcificaciones en seno renal izquierdo

Impresión:
Sin evidencias de compromiso pulmonar por Metotrexato ni AR. Ateromatosis aortocoronaria y de vasos supraaórticos. Hernia hiatal por deslizamiento.